Informe de TC de tórax
Hallazgos: Árbol tráqueo-bronquial principal permeable, con secreciones en la tráquea que se movilizan. Pequeños focos de relleno alveolar en el segmento basal lateral del lóbulo inferior derecho. Opacidades finas reticulares bibasales asociadas a bronquiolectasias por tracción en el lóbulo inferior izquierdo. Moderado enfisema centrolobulillar. Atelectasias subsegmentarias en la língula y lóbulo medio. En el segmento medial del lóbulo medio se observa un nódulo plano de 10 mm de diámetro mayor (imagen 105). No se observan otros nódulos mayores de 4 mm. Superficies pleurales sin alteraciones. No se observa derrame pericárdico. Corazón de tamaño normal. Calcificaciones en el plano se la válvula aórtica. Dilatación aneurismática de la aorta ascendente con un diámetro transverso de 50 mm. El cayado aórtico mide hasta 40 mm. Placas calcificadas aórticas, en tronco supraaórtico y arterias coronarias. Linfonodos paratraqueales derechos de hasta 5 mm. Pequeña hernia hiatal por deslizamiento. Calcificación en la vesícula biliar que puede corresponder a un cálculo. En el polo superior del riñón izquierdo se observa una imagen de aspecto quístico de 59 mm y densidad líquida. Cambios degenerativos en los cuerpos vertebrales dorsales y área esclerótica de contornos bien definidos en el cuerpo vertebral de L1 de aspecto benigno.
Impresión: Regresión parcial de cambios inflamatorios basales derechos y de la língula. Dilatación aneurismática de la aorta ascendente y cayado aórtico. Enfisema moderado. Ateromatosis aórtica y coronaria.